TC DE TÓRAX
HALLAZGOS: Árbol traqueo-bronquial principal permeable. Moderado neumotorax derecho. Opacidades de relleno alveolar en segmento posterior del lóbulo superior derecho y basal del lóbulo inferior. No se observa derrame pleural. Corazón de tamaño normal. No se observa derrame pericárdico. Moderado neumomediastino Grandes vasos mediastínicos de trayecto y calibre conservados. No se observan linfonodos mediastínicos aumentados de tamaño. Multiples fracturas de arcos costales derechos desde el 1er al 9no, algunas de ellas conminutas y desplazadas.. Destacando importante conminución del 3er arco costal con fragmento óseo que contacta la superficie pulmonar, doble rasgo de fractura desde el 2do al 5to arco, con solución de continuidad de la pleura parietal en relación a sitios fracturas. Fracturas de las 4ta, 5ta y 12va apófisis transversas derechas, no desplazadas. Fracturas conminutas de la clavícula y escápula derecha. Aumento de partes blandas adyacente a los sitios de fractura. No se observan colecciones definidas. Extenso enfisema de partes blandas que se prolonga hacia región cervical.
IMPRESIÓN: Múltiples fracturas costales derechas, desplazadas. Fracturas conminutas de clavícula y escápula derecha. Moderado neumotórax asociado a áreas de contusión pulmonar derecha. Neumomediastino. Enfisema de partes blandas de la pared torácica y región cervical.